Informe de TC de tórax
Hallazgos: Árbol tráqueo-bronquial principal permeable. Pulmones bien insuflados, sin imágenes de condensación. Numerosos nódulos pulmonares solidos bilaterales de distintos tamaños, los mayores de hasta 6mm. de diámetro. Áreas de enfisema centrolobulillar bilateral en lóbulos superiores. No se observa derrame pleural. Grandes vasos mediastínicos de trayecto y calibre normal. No se observa linfonodos mediastínicos aumentados de tamaño. Corazón de tamaño normal. Esqueleto torácico impresiona sin alteraciones.
Impresión diagnóstica: Nódulos pulmonares bilaterales, que pueden estar en contexto de implante secundario. Enfisema pulmonar.